DESCRIPCIÓN DE HALLAZGOS:
Se observa importante disminución de los infiltrados pulmonares centro-lobulillares y de los focos de condensación de los lóbulos inferiores los cuales han desaparecido en prácticamente su totalidad. Persisten algunos fenómenos atelectásicos en el lóbulo inferior derecho. Persiste un patrón de atenuación en “vidrio esmerilado difuso” con algunas áreas de respeto. El árbol tráqueo bronquial principal se observa permeable. No se observa linfonodos mediastínicos aumentados de tamaño. El corazón se observa de tamaño dentro de rangos normales. El examen no está hecho con técnica de angiografía de arterias pulmonares de modo que no es posible evaluar en forma comparativa con tomografía computada previa. Persiste sin embargo algunos defectos de llenado compatibles con trombos en el tronco anterior de la rama pulmonar derecha, ramas segmentarias del lóbulo superior y rama interlobar derecha. El tronco de la arteria pulmonar se observa de calibre normal. Derrame pleural laminar bilateral. Placas ateromatosas en las paredes aórticas. Línea venosa en tronco venoso braquio cefálico.